TOMOGRAFÍA COMPUTADA DE TÓRAX

DESCRIPCIÓN DE HALLAZGOS:
Cánula de traqueostomía bien posicionada Secreciones bronquiales proximales a traqueostomía. Tubos de drenaje en espacio pleural, a izquierda con extremo distal en situación parahiliar y un segundo tubo a derecha con extremo en relación al aspecto posterior del lóbulo superior derecho. Resolución del neumotórax izquierdo. Persiste leve neumotórax derecho, de similar cuantía. Significativa disminución de la atelectasia del lóbulo inferior del izquierdo, persistiendo las atelectasias parciales en el lóbulo inferior derecho. No han aparecido focos de condensación. Nódulos pulmonares sin cambios. Similar derrame pleural bilateral laminar. No se identifican linfonodos mediastínicos mayores de 10 mm. Corazón de tamaño normal. Catéter venoso central periférico derecho con extremo distal en vena cava superior y catéter venoso central yugular izquierdo con extremo distal en vena innominada, sin cambios. Catéter de hemodiálisis yugular derecho con extremo distal insinuado en aurícula derecha. Ausencia de contraste y disminución de calibre en relación a la vena yugular derecha, como signos de trombosis de aspecto crónico. Cambios post quirúrgicos de esternotomía media con suturas metálicas. Pequeña colección de 2 x 1,8 cm sobre el aspecto superior del manubrio esternal. Sonda enteral con extremo distal infradiafragmático.

IMPRESIÓN:
Persiste leve neumotórax derecho. Resolución del neumotórax izquierdo. Derrame pleural bilateral láminar. Cambios postquirúrgicos de esternotomía media, donde ha aparecido una pequeña colección sobre el manubrio esternal. Persiste en atelectasias parciales del lóbulo inferior derecho. Trombosis de la vena yugular derecha, de aspecto crónico. Resto sin cambios.